Tomografía computada de tórax

Descripción de hallazgos:
Arbol tráqueo bronquial principal permeable. No se observa focos de condensación. Nódulos pulmonares de 4 mm en el segmento apical del lóbulo superior derecho y basal antero-medial del lóbulo inferior izquierdo, sin cambios. Nódulo de 3 mm en el segmento superior del lóbulo inferior derecho, sin cambios. Persiste una opacidad nodular de 5 mm en el segmento basal anterior del lóbulo inferior derecho, sin cambios. No se identifican nuevos nódulos. No se observa derrame pleural. Cámaras cardíacas de tamaño normal. Vasos mediastínico de calibre normal. No se observan linfonodos mediastínicos de tamaño. Linfonodos cervicales inferiores izquierdos de hasta 11 mm, inespecíficos, de mayor tamaño que en examen previo. Esqueleto óseo sin alteraciones relevantes. Reservorio en pared torácica anterior izquierda, con catéter con extremo en vena innominada.

Impresión:
Nódulos pulmonares de naturaleza indeterminada, sin cambios respecto a estudio previo. Linfonodos cervicales inferiores izquierdos discretamente aumentados de tamaño.